TC de tórax
Hallazgos: Moderado artefacto de movimiento respiratorio, que degrada la calidad del estudio. Tráquea y bronquios principales permeables. Secreciones traqueales espumosas en el tercio superior secreciones hipodensas en los bronquios segmentarios de los lóbulos inferiores. Severo enfisema centro lobulillar y paraseptal que compromete ambos campos pulmonares en su totalidad, con algunas bulas especialmente en los lóbulos superiores. Se reconoce dos opacidades nodulares focales, en el lóbulo superior izquierdo de 15 mm (imagen 75) y en el segmento superior del lóbulo inferior izquierdo de 12 mm (imagen 88), que no ha variado de tamaño respecto examen previo. Ha aparecido una pequeña opacidad subpleural de 7 mm en el segmento basal lateral del lóbulo inferior izquierdo (imagen 95). Relleno alveolar periférico en el lóbulo inferior derecho. Superficies pleurales y pericardio sin alteraciones. Ha desaparecido el derrame pleural bilateral. Corazón de tamaño normal. Calcificaciones coronarias. Grandes vasos mediastínicos de calibre y trayecto normales. No se observan linfonodos mediastínicos aumentados de tamaño. Esqueleto torácico sin lesiones traumáticas ni destructivas evidentes.
Impresión: Severo enfisema pulmonar. Relleno alveolar en el lóbulo inferior derecho, con signos de obstrucción bronquial, impresiona de origen inflamatorio - infeccioso. Opacidades nodulares focales izquierdas, dos estables en tamaño y una de reciente aparición. Se sugiere controlar en 3 meses. Ateromatosis coronaria.